Descripción de hallazgos: Árbol traqueobronquial principal permeable. Patrón en mosaico, con áreas de vidrio esmerilado parcheadas de predominio en los dos tercios inferiores de ambos pulmones, con algunas áreas de compromiso peribroncovascular en el lóbulo superior izquierdo y lóbulo medio, asociadas a algunas bronquiectasias cilíndricas principalmente en língula y lóbulo medio y a pequeñas zonas de retículo en LSI y lóbulo medio. Algunos pequeños nódulos calcificados bilaterales, benignos. No se observa nódulos sospechosos. Bandas atelectásicas en lóbulo medio y língula. Superficies pleurales y pericardio sin alteraciones. Corazón con leve dilatación de la aurícula izquierda. Ateromatosis coronaria. Ateromatosis aórtica y de vasos supraaórticos parcialmente calcificada. La arteria pulmonar mide 29 mm. Pequeña dilatación sacular del arco aórtico. No se observa linfonodos mediastínicos aumentados de tamaño. Algunos linfonodos mediastínicos e hiliares calcificados. Pequeña hernia hiatal por deslizamiento. Hipercifosis dorsal asociado a importantes cambios degenerativos en columna y acuñamiento anterior del cuerpo de la 6° vértebra torácica. No se identifica lesiones destructivas. Costillas cervicales bilaterales. Secuelas de fracturas costales anteriores y posteriores derechas. Calcificaciones renales izquierdas.
Impresión: Enfermedad pulmonar difusa con mínima fibrosis y predominio de vidrio esmerilado, entre los diagnósticos diferenciales considerar alveolitis extrínseca y NSIP. Ateromatosis aortocoronaria y de vasos supraaórticos. Fractura por compresión de la 6° vértebra dorsal. Pequeño aneurisma sacular del arco aórtico. Hernia hiatal.